DESCRIPCIÓN DE HALLAZGOS:
Árbol traqueo bronquial principal permeable. Grandes vasos mediastínicos de trayecto y calibre normal. El tronco de la arteria pulmonar mide 27 mm, la aorta descendente 34 mm y la aorta descendente 25 mm. Aterosclerosis aórtica y coronaria. Pulmones bien insuflados, sin imágenes de condensación. Los tres nódulos pulmonares descritos en el TAC previo no presentan cambios. No se observan nuevos nódulos pulmonares. Superficies pleurales y pericardio sin alteraciones. Corazón de tamaño normal. No se observan linfonodos mediastínicos aumentados de tamaño. Esqueleto torácico sin lesiones. Nódulo cutáneo anterior sin cambios.

IMPRESIÓN DIAGNÓSTICA:
Nódulos pulmonares sin cambios respecto a examen previo.